TC de tórax
Hallazgos: Árbol tráqueo-bronquial principal permeable. Grandes vasos mediastínicos de trayecto y calibre normal. Pulmones bien insuflados, sin sombras de condensación. Se identifican nódulos: uno de 2 mm en segmento anterior del LSD otro de 6 mm en segmento posterior. Nódulo de 4 mm en segmento apical lobulo Inferior derecho en vidrio esmerilado. No se observa derrame pleural. No se observa linfonodos mediastínicos aumentados de tamaño. Corazón de tamaño normal. Quistes hepáticos.
Impresión: Nódulos pulmonares de naturaleza indeterminada. Se sugiere controlar en plazo de 6 meses.